TC de tórax
Antecedentes clínicos: Tumorectomía. Control. Neumotórax.
Descripción de hallazgos: Al comparar con estudio previo se ha reexpandido parcialmente el pulmón derecho y en menor cuantía el pulmón izquierdo. Derrame pleural izquierdo marginal. Se ha retirado tubos de drenaje que ingresaban por la región anterior. El tubo de drenaje posterior izquierdo no tiene relación con el neumotórax. Cambios quirúrgicos en el pulmón izquierdo y mediastino. El bronquio del segmento anterior está relacionado con la área quirúrgica y se encuentra inmediatamente adyacente a la superficie pleural. No puedoe descartar una comunicación con la pleura, aunque ésta no es evidente. Focos de atelectasia en el pulmón izquierdo. Corazón desviado a izquierda. Grandes vasos en el mediastínicos sin cambios. No se observan adenopatías. No se observan colecciones. Disminución del enfisema de partes blandas de la pared torácica.
Impresión diagnóstica: Disminución del neumotórax bilateral al comparar con estudio anterior. Disminución del enfisema de las partes blandas de la pared torácica. Cambios quirúrgicos izquierdos, con bronquio del segmento anterior inmediatamente adyacente a la pleura visceral.